Tomografía computada de tórax
Hallazgos: Tráquea y bronquios principales permeables. No se observa imágenes de condensación. Nódulos pulmonares bilaterales, el de mayor tamaño mide 6 mm, ubicado en el segmento superior del lóbulo inferior derecho, sin cambios respecto estudio previo. No han aparecido nuevos nódulos. Superficies pleurales y pericardio sin alteraciones. Corazón de tamaño normal. Grandes vasos mediastínicos de trayecto y calibre normal. No se observan adenopatías mediastínicas. Esqueleto torácico sin lesiones traumáticas ni destructivas.
Impresión diagnóstica: Nódulos pulmonares bilaterales de naturaleza indeterminada, sin cambios respecto estudio previo.